Hallazgos:
Tráquea y bronquios principales permeables. Las diminutas opacidades en “vidrio esmerilado” vistas en estudio previo actualmente se ven representadas por opacidades lineales, sin variaciones, de aspecto inespecífico. En particular, no se observa variaciones respecto de control previo. No hay derrame pleural ni neumotórax. En el mediastino el corazón y los grandes vasos son de calibre y trayecto normal. No hay alteraciones pericárdicas. En cuanto a las lesiones óseas escleróticas, éstas persisten, pero además hay un aumento difuso de la densidad tomográfica del esqueleto, que puede estar en relación a tratamiento paliativo.

Impresión:
Examen sin variaciones significativas respecto de control previo. INFORME PACIENTE PROTOCOLO SEGÚN RECIST LESIONES TARGET: No hay LESIONES NO TARGET Nº Órgano Subsitio 1 Pulmon derecho Segmento basal posterior LID Presente X Ausente Ä 2 Columna dorsal Lesiones vertebrales blasticas Presente X Ausente Ä LESIONES NUEVAS : No Hay